Tomografía computada de tórax

Hallazgos:
Persisten los signos de edema pulmonar. Derrame pleural bilateral. La pequeña consolidación en el lóbulo medio ha aumentado levemente. Ha aumentado la consolidación en el lóbulo inferior derecho y levemente en el izquierdo. Grandes vasos de configuración y calibre conservado. Corazón de tamaño normal. Linfonodos mediastínicos aumentados de tamaño, sin cambios.

Impresión diagnóstica:
Signos de edema pulmonar y derrame pleural bilateral sin cambios al comparar con estudio anterior. Ha aumentado la consolidación pulmonar en los lóbulos inferiores, especialmente en el LID. Leve aumento del foco de consolidación pulmonar en el lóbulo medio.